TC de tórax

Hallazgos:
Examen técnicamente adecuado, con buena opacificación de la arteria pulmonar y sus ramas. No se observa defectos de llene en el árbol arterial pulmonar compatibles con trombos. Tronco de la arteria pulmonar de calibre normal, mide 20 mm de diámetro. Cámaras cardiacas de tamaño conservado, con relación VD/VI < 1. Aorta torácica permeable y de calibre normal. No se observan linfonodos mediastínicos aumentados de tamaño. Leve derrame pleural bilateral. Pericardio sin alteraciones. Árbol traqueo-bronquial principal permeable. No se observa imágenes de condensación ni nódulos sospechosos. Opacidades en vidrio esmerilado bilaterales de predominio en las bases pulmonares, asociadas a engrosamiento septal liso de predominio también bibasal. Nódulo calcificado de 3 mm en segmento superior de lóbulo inferior derecho, benigno. Esqueleto torácico sin lesiones agresivas.

Impresión:
Examen sin evidencias de tromboembolismo pulmonar. Opacidades en vidrio esmerilado bibasales con engrosamiento septal liso y leve derrame pleural bilateral, sugerentes de congestión pulmonar, que en comparación con radiografía de tórax previa se encuentra en regresión.